TC DE TÓRAX

HALLAZGOS:
Tráquea y bronquios principales permeables y de calibre normal. Granuloma calcificado en el lóbulo superior derecho. No se observan focos de condensación ni signos de enfermedad intersticial. Grandes vasos de configuración y calibre conservado. Ateromatosis aórtica. Corazón de tamaño normal. Linfonodos hiliares y mediastínicos de tamaño normal. Hernia hiatal por deslizamiento. Cambios degenerativos de columna dorsal. Ascenso del hemidiafragma derecho. Hernias de Bochdalek bilateral con contenido adiposo.

IMPRESIÓN:
Granuloma calcificado en el lóbulo superior derecho. Ateromatosis aórtica. Hernia hiatal. Hernias de Bochdalek.